TOMOGRAFÍA COMPUTADA DE TÓRAX
DESCRIPCIÓN DE HALLAZGOS: Pequeños nódulos pulmonares bilaterales sin cambios al comparar con estudio anterior. No se observan focos de condensación. No se observa derrame pleural. Grandes vasos de trayecto y calibre conservado. Corazón de tamaño normal. Discreta cantidad de líquido pericárdico. Linfonodos hiliares y mediastínicos normales.
IMPRESIÓN: Nódulos pulmonares sin cambios al comparar con estudio previo.